Tomografía computada de tórax
Hallazgos: Árbol traqueo-bronquial principal permeable. Bronquio traqueal para el segmento apical del LSD. Pulmones adecuadamente insuflados, con algunos focos en vidrio esmerilado en lóbulo superior e inferior derecho. En el segmento basal posterior derecho se identifica una imagen nodular sólida de bordes definidos, de 32 mm, con densidad adiposa y una cavitación excéntrica que impresiona determinar un nivel hidroaéreo. Superficies pleurales y pericardio sin alteraciones. Corazón de tamaño normal. Grandes vasos mediastínicos de trayecto y calibre normales. El tronco de la arteria pulmonar mide 24mm. No se observan linfonodos mediastínicos aumentados de tamaño. Esqueleto torácico sin lesiones.
Impresión: Nódulo pulmonar derecho cavitado, que plantea los diagnósticos diferenciales de absceso o secuela parenquimatosa de granulomatosis de Wegener.